TC DE TÓRAX
ANTECEDENTES: Disnea de esfuerzo. Fibrilación auricular.
HALLAZGOS: Tráquea y bronquios permeables. Leve engrosamiento de paredes bronquiales bilateral, mayor hacia las bases. Tenue aumento atenuación en vidrio esmerilado bilateral con tendencia a ocupar las regiones centrolobulillares en las zonas superiores y algo más difuso y menos destacado en las regiones inferiores. Banda atelectásicas subsegmentarias basales. Algunas áreas de menor atenuación que sugieren atrapamiento aéreo. No se identifican focos de condensación ni nódulos mayores de 3 mm. Superficies pleurales normales. Aorta torácica de trayecto y calibre conservado. Algunas placas de calcio la pared aórtica y arterias coronarias. Corazón con aumento de tamaño de las aurículas. Linfonodos hiliares y mediastínicos tamaño normal. Pequeña hernia hiatal por deslizamiento. Estructura ósea sin lesiones destructivas o infiltrativas.
IMPRESIÓN: Cardiomegalia con elementos que siguieren algún grado de edema intersticial (engrosamiento bronquial y opacidades centrolobulillares). Los hallazgos en el parénquima podrían plantear el diagnóstico diferencial con cambios inflamatorios de la vía aérea, de la regiones peribronquiales y centrolobulillares por ej por una reacción de hipersensibiidad.